TC de tórax
Hallazgos: Árbol tráqueo-bronquial principal permeable. Pequeño traqueocele posterolateral derecho. Se ha resuelto el vidrio esmerilado periférico bilateral y casi totalmente las condensaciones, sólo persisten algunos focos periféricos en el segmento posterior del lóbulo superior derecho y algunas bandas parenquimatosas periféricas paralelas a la superficie pleural. Pulmones disminuidos de volumen, especialmente los lóbulos inferiores. Bronquiolectasias y bronquiectasias por tracción de distribución periférica y predominio basal, asociadas a retículo, sin panalización, que han aumentado levemente en los lóbulos inferiores y língula. Leve enfisema paraseptal y centroacinar, sin cambios. Superficies pleurales y pericardio sin alteraciones. No se observa derrame pleural. Corazón de tamaño normal. Grandes vasos mediastínicos de trayecto y calibre normales. Leve ateromatosis del arco aórtico y vasos coronarios izquierdos. No se observaron adenopatías ni lesiones óseas agresivas. Cálculo calcificado en el lumen vesicular.
Impresión: Resolución casi completa de la neumonía multifocal, con evolución a fibrosis pulmonar. Enfisema pulmonar. Ateromatosis aortocoronaria. Colelitiasis.